TC de tórax

Descripción de hallazgos:
Árbol tráqueo-bronquial principal permeable. Engrosamiento peribronquial segmentaria leve. Ascenso del hemidiafragma izquierdo. No se observa interrupción de la continuidad del diafragma. Bandas atelectásicas basales izquierdas. Escaso patrón reticular periférico en ambos lóbulos superiores, mayor a derecha con áreas parcheadas de vidrio esmerilado, más evidente en el lóbulo inferior derecho. Fibrosis periosteofitaria derecha. No se observan focos de condensación ni nódulos. Grandes vasos mediastínicos de trayecto y calibre normales. Escasas placas ateromatosas aórticas. No se observa derrame pleural ni neumotórax. No se observan adenopatía mediastínicas, hiliares ni en la pared torácica. Corazón de tamaño normal. No hay derrame pericárdico. Estructura ósea sin hallazgos de relevancia que consignar. Quiste renal izquierdo de 9 mm.

Impresión:
Ascenso del hemidiafragma izquierdo con aspecto de una parálisis frénica. Enfermedad pulmonar intersticial con escasos elementos de fibrosis.